Tomografía computada de tórax
Descripción de hallazgos: Árbol traqueo bronquial principal permeable. En el parénquima pulmonar aparecen numerosos nódulos la mayoría de ellos en “vidrio esmerilado”, siendo el de mayor tamaño con esta característica uno ubicado en la región subpleural del segmento anterior del lóbulo superior derecho, que mide 15 mm, nódulo cavitado anterior del lóbulo inferior izquierdo de 6 mm. Nódulo sub-sólido de 5 mm en segmento superior de lóbulo inferior izquierdo. No se observa derrame pleural. En el mediastino no se demuestra adenopatías. Aorta y arteria pulmonar de calibre normal. Silueta cardíaca de tamaño normal. Cambios post quirúrgicos en la región dorsal paramediana izquierda. En la mama derecha se observa varios nódulos, siendo el de mayor tamaño un nódulo polilobulado de 2.2 cm, ubicado en cuadrante infero interno. Aumento de tamaño de la glándula tiroides, la que se observa marcadamente heterogénea.
Impresión: Múltiples nódulos pulmonares, la mayoría de ellos en “vidrio esmerilado”, plantea el diagnóstico diferencial entre implantes secundarios y lesiones de origen inflamatorio, eventualmente controlar con tomografía computada en 4-6 semanas. Múltiples nódulos en mama derecha.